Descripción de hallazgos: Arbol traqueobronquial principal permeable. Bronquiectasias cilíndricas leves en las regiones basales, más evidente en el LID, con tenue mosaico, lo que puede estar en contexto de obstrucción bronquial asociada. Fibrosis limitada al segmento apical del LII con algunas imágenes de enfisema, dilatación bronquial y calcificaciones. Aumento de atenuación en vidrio esmerilado apical bilateral levemente mayor en el LSI, sin otros hallazgos asociados. No se observan focos de condensación. En el segmento superior del lóbulo inferior izquierdo en relación a la cisura, se observa cavidad mal definida, de aspecto cicatricial, con imágenes con densidad cálcica en su interior, sugerente de broncolitos. Leve engrosamiento pleural basal, asociado a dos calcificaciones puntiformes. Pericardio sin alteraciones. Vasos mediastínicos de trayecto y calibre conservado. El tronco de la arteria pulmonar mide 27 mm, la raíz de la aorta mide 36 mm, Ateromatosis calcificada del cayado Aórtico, vasos supraaórticos y arterias coronarias. Corazón aumentado de tamaño. No se observan linfonodos aumentados de tamaño. Nódulo suprarrenal izquierdo de 12 mm, con densidad de partes blandas, de aspecto indeterminado. Aplastamiento de cuerpo vertebral dorsal medio, antiguo. Fracturas costales bilaterales.
Impresión: Bronquiectasias basales bilaterales y posible obstrucción de la vía aérea distal. Foco de fibrosis cicatricial en el segmento apical del LSI. Vidrio esmerilado apical bilateral inespecífico, con mayor probabilidad inflamatorio. Cardiomegalia. Ateromatosis aórtica, de vasos supraaórticos y arterias coronarias.